TC de tórax

Hallazgos:
Árbol tráqueo-bronquial principal permeable. Algunas bronquiectasias cilíndricas en la base pulmonar izquierda. Pulmones sin imágenes de condensación. Leve enfisema pulmonar paraseptal. Nódulo sólido de 6 mm en el segmento posterior del lóbulo superior derecho (imagen 107). Otros nódulos sólidos subpleurales en el lóbulo medio, el mayor de 5 mm (imagen 167 y 184) Atelectasias lineales en ambas bases, mayores a izquierda. No se observa derrame pleural. Corazón de tamaño normal. Pericardio sin alteraciones. Grandes vasos mediastínicos de trayecto y calibre normal. El tronco de la arteria pulmonar mide 22 mm. Ateromatosis calcificada del arco aórtico. No se observa linfonodos mediastínicos aumentados de tamaño. Leve espondilosis dorsal. Secuela de fracturas costales anteriores izquierdas. Sin lesiones óseas de carácter agresivo. Pequeña hernia hiatal por deslizamiento. Colelitiasis.

Impresión:
Nódulos pulmonares derechos, de naturaleza indeterminada. Enfermedad ateromatosa de la aorta. Escasas bronquiectasias basales izquierdas. Leve enfisema pulmonar. Hernia hiatal.